TC DE TÓRAX

DESCRIPCIÓN DE HALLAZGOS:
Árbol traqueo-bronquial principal permeable. No se identifican focos de condensación. Se observan 2 pequeños nódulos sólidos de 4 mm en lóbulo medio (imágenes 137 y 147), uno de ellos de morfología poligonal. Superficies pleurales y pericardio sin alteraciones. Corazón de tamaño normal. Vasos coronarios con calcificaciones parietales. Grandes vasos mediastínicos de trayecto y calibre conservados. No se observa linfonodos mediastínicos ni hiliares aumentados de tamaño. Esqueleto torácico sin lesiones infiltrativas ni traumáticas evidentes. Pequeño nódulo de 5 mm en lóbulo tiroideo izquierdo.

IMPRESIÓN DIAGNÓSTICA:
Pequeños nódulos pulmonares derechos, indeterminados. Ateromatosis de vasos coronarios. Nódulo tiroideo.